Informe de TC de tórax
Descripción de hallazgos: Árbol tráqueo-bronquial principal permeable. No se observa focos de condensación. Nódulos pulmonares bilaterales de hasta 5 mm, sin cambios significativos respecto de estudio previo. No han aparecido nuevos nódulos. Corazón de tamaño normal. No se observa derrame pleural. Pericardio sin alteraciones. Grandes vasos mediastínicos de trayecto y calibre normales. No se observa linfonodos mediastínicos aumentados de tamaño. Esqueleto torácico sin lesiones óseas traumáticas ni infiltrativas evidentes. Nódulo tiroideo izquierdo, de 7 mm, sin cambios. Catéter venoso central subclavio izquierdo, con extremo distal insinuado en vena cava superior.
Impresión: Nódulos pulmonares bilaterales sin cambios. Nódulo tiroideo izquierdo, sin cambios de tamaño.